Hallazgos: Árbol traqueo-bronquial principal permeable. Pulmones sin imágenes de condensación ni nódulos sospechosos. Superficies pleurales y pericardio sin alteraciones. Corazón de tamaño normal. Grandes vasos mediastínicos de trayecto y calibre normales. No se observan linfonodos mediastínicos aumentados de tamaño. Esófago-entero anastomosis amplia, sin masas adyacentes. Esqueleto torácico sin evidencia de lesiones destructivas. Reservorio de quimioterapia subcutáneo pectoral derecho con extremo de catéter en vena cava superior.
Impresión: Examen sin evidencias de diseminación de primario conocido en el tórax.